TC de tórax

Hallazgos:
Vía aérea principal permeable. No se observa focos de condensación. Persiste nódulo en vidrio esmerilado en el segmento apical del lóbulo superior izquierdo de 7 mm, que no ha variado en sus características ni de tamaño. Pequeño nódulo mal definido de 3 mm en el segmento medial del lóbulo medio, también sin cambios. No han aparecido otros nódulos. Leve derrame pleural bilateral. Grandes vasos mediastínicos de calibre normal. Corazón aumentado de tamaño a expensas de ventrículos. Leve derrame pericárdico. No se observa adenopatías mediastínicas ni hiliares. Esqueleto torácico sin lesiones destructivas. Cálculo calcificado en el lumen vesicular.

Impresión:
Nódulos pulmonares bilaterales estables desde 2011. Leve derrame pleural bilateral y leve derrame pericárdico. Cardiomegalia. Colelitiasis.